Tomografía computada de tórax
Descripción de hallazgos: Tubo de intubación oro-traqueal, con su extremo distal aproximadamente a 27 mm de la carina. Sonda enteral que discurre a través del esófago con su extremo en distal en el abdomen. Vía venosa central yugular derecha, con su extremo distal en la aurícula derecha. Árbol traqueo-bronquial principal permeable. Se observan focos de condensación y atelectasia que comprometen la totalidad del LII y en forma parcial el LID, con respeto de los segmentos anterior y medial, asociados a moderado derrame pleural bilateral, sin signos tomograficos de loculación. Pericardio sin alteraciones. Dilatación del ventrículo izquierdo. Grandes vasos mediastinicos de trayecto y calibre normales. No se observan linfonodos mediastínicos aumentados de tamaño. Aumento del número de linfonodos axilares bilaterales. Esqueleto torácico sin lesiones.
Impresión: Focos de condensación y atelectasia bibasales, que pueden estar en el contexto de patología inflamatoria-infecciosa. Moderado derrame pleural bilateral. Dilatación del ventrículo izquierdo.